Descripción de hallazgos:
Examen técnicamente adecuado, con buena opacificación de la arteria pulmonar y sus ramas. No se observan defectos de llene en el árbol arterial pulmonar compatibles con trombos. Tronco de la arteria pulmonar de 29 mm de diámetro. Cámaras cardiacas de tamaño conservado, con relación VD/VI < 1. Grandes vasos mediastínicos de trayecto y calibre normales, con placas de ateroma calcificadas en el arco aórtico origen de los vasos supraaórticos y en las arterias coronarias. No se observan linfonodos mediastínicos aumentados de tamaño. Derrame pleural bilateral, moderado a izquierda y leve a derecha. Árbol traqueo-bronquial principal permeable. No se observan imágenes de condensación ni nódulos pulmonares de carácter sospechoso. Atelectasias subsegmentarias en ambos lóbulos superiores, língula y lóbulos inferiores, con un engrosamiento septal liso hacia las bases y opacidades difusas en vidrio esmerilado. Esqueleto torácico sin lesiones traumáticas ni infiltrativas evidentes.

Impresión:
Examen sin evidencias de tromboembolismo pulmonar. Derrame pleural bilateral, moderado a izquierda y leve a derecha, con atelectasias subsegmentarias bibasales. Ateromatosis aorto-coronaria.